Hallazgos: Las opacidades nodulares visibles en tomografía previa han desaparecido prácticamente en su totalidad por lo que posiblemente corresponden a pequeños focos inflamatorios. El árbol tráqueo bronquial principal se observa permeable. Las estructuras vasculares mediastínicas no presentan alteraciones. No se observa linfonodos mediastínicos aumentados de tamaño. Cateter de quimioterapia en vena cava superior. Cámaras cardíacas de tamaño normal.